TC de tórax
Descripción de hallazgos: Examen técnicamente adecuado, con buena opacificación de la arteria pulmonar y sus ramas. No se observan defectos de llene en el árbol arterial pulmonar compatibles con trombos. Tronco de la arteria pulmonar de 28 mm de diámetro. Cámaras cardiacas de tamaño conservado, con relación VD/VI < 1. Grandes vasos mediastínicos sin alteraciones. No se observan linfonodos mediastínicos aumentados de tamaño. No se observa derrame pleural. Pericardio sin alteraciones. Árbol traqueo-bronquial principal permeable. Leve engrosamiento bronquial difuso. Pulmones adecuadamente insuflados. Retículo subpleural bibasal asociado a panalización de ambas bases pulmonares y segmento medial del lóbulo medio, sin lesiones quistes pulmonares son pleurales bilaterales difusos. No se observan imágenes de condensación ni nódulos pulmonares mayores de 5 mm de diámetro Esqueleto torácico con cambios degenerativos. Fractura costal antigua de 6, 7 y 8va costilla izquierda.
Impresión: Examen sin evidencias de tromboembolismo pulmonar. Enfermedad pulmonar difusa de aspecto crónico con patrón tipo UIP.